INFORME DE TC DE TÓRAX
HALLAZGOS: Tráquea y bronquios permeables, de calibre conservado. Persisten signos de una enfermedad pulmonar intersticial. Las imágenes de fibrosis no presentan variaciones. No se han agregado focos de condensación, vidrio esmerilado o nódulos. No se observa derrame pleural. Corazón y grandes vasos del mediastino sin cambios. Han disminuido de tamaño algunos de los linfonodos mediastínicos prominentes visibles en estudio anterior. No se observan lesiones óseas.
IMPRESIÓN DIAGNÓSTICA: Enfermedad pulmonar intersticial fibrosa asociado a colagenopatía, sin cambios significativos al comparar con estudio previo.